Hallazgos:
Vía aérea principal permeable. Opacidades en vidrio esmerilado en todos los lóbulos, de distribución predominantemente periférica y, en menor medida, peribroncovascular. Atelectasias subsegmentarias bibasales. No se identifican nódulos sospechosos. No se observa derrame pleural ni pericárdico. Corazón de tamaño normal. Mínima ateromatosis coronaria. Dilatación del tronco de la arteria pulmonar, mide 38 mm. Resto de los grandes vasos mediastínicos de calibre normal. No se observa linfonodos aumentados de tamaño. Esqueleto torácico sin lesiones traumáticas ni destructivas. Hemangioma en el cuerpo vertebral T7. Como variante anatómica, se identifica la 1° costilla izquierda hipoplásica, que articula con el 2° arco costal. Colecistolitiasis múltiple, sin cambios inflamatorios perivesiculares. Quiste hepático simple de 10 mm en el segmento IV.

Impresión:
Neumonía multifocal, con patrón típico de COVID-19. Leve dilatación del tronco de la arteria pulmonar, hallazgo inespecífico. Mínima ateromatosis coronaria. Colecistolitiasis. Quiste hepático simple en el segmento IV.